TOMOGRAFÍA COMPUTADA DE TÓRAX

HALLAZGOS:
Tráquea y bronquios principales de calibre normal. Pulmones adecuadamente insuflados, foco triangular de relleno alveolar periférico en el segmento apical del lóbulo superior derecho y múltiples focos de distribución periférica, la mayoría con densidad en vidrios esmerilado distribuidos en ambos lóbulos inferiores, mayor a derecha. Cabe consignar que dichos focos no eran evidentes en estudios previos. Corazón levemente aumentado de tamaño. No observo derrame pleural ni pericárdico.

IMPRESIÓN:
Múltiples focos de relleno alveolar de distribución periférica, plantea neumonia organizada y neumonia eosinófila entre los diagnósticos diferenciales. Cardiomegalia.